Tomografía computada de tórax

Descripción de hallazgos:
Vía aérea principal permeable. Ha disminuido significativamente el compromiso alveolar multifocal bilateral, actualmente sólo se observa algunas opacidades parcheadas en vidrio esmerilado en los lóbulos superiores y otras más homogéneas en los lóbulos inferiores. No se observa focos de condensación. Bronquiolectasias en los lóbulos inferiores. Leve enfisema pulmonar paraseptal. Opacidad pleuroparenquimatosa en banda en el segmento basal anterior del lóbulo inferior derecho, inespecífica. No se observa nódulos pulmonares de carácter sospechoso. Derrame pleural laminar bilateral. Grandes vasos mediastínicos de calibre normal. Calcificaciones parietales en aorta y troncos supraaórticos. Corazón de tamaño normal. Leve cantidad de líquido pericárdico. No se observaron adenopatías. Algunos linfonodos mediastínicos calcificados. Imágenes lineales hiperdensas en regiones mamarias, posiblemente calcificaciones vasculares. Signos de edema del tejido adiposo subcutáneo de la pared toracoabdominal. Sin lesiones óseas de carácter agresivo. Disminución de altura de cuerpos vertebrales dorsales inferiores, con acuñamiento especialmente de T8. Catéter central subclavio derecho con extremo distal insinuado en aurícula derecha. Esófago medio y distal dilatado, con contenido líquido.

Impresión diagnóstica:
Significativa disminución del compromiso alveolar multifocal. Derrame pleural laminar bilateral. Leve derrame pericárdico Enfisema pulmonar. Ateromatosis aórtica. Dilatación esofágica. Acuñamiento de T8.